Hallazgos:
No se observa engrosamientos parietales aórticos, flap de disección ni hematoma intramural. Dilatación de la aorta torácica en los segmentos sinusal, ascendente y descendente proximal, inmediatamente distal al istmo, que es de pequeño calibre. Elongación de los segmentos proximales de los vasos supraaórticos. Los orígenes de los troncos supraaórticos, tronco celíaco, arteria mesentérica superior y arterias renales permeables. Arteria polar inferior renal izquierda. Escasas placas calcificadas en cayado aórtico y segmento proximal subclavia derecha. Medidas de la aorta: Segmento Medida (mm) Anillo valvular 28 x 23 Porción sinusal 48 x 45 x 44 Unión sino-tubular 48 x 47 Aorta ascendente proximal 47 x 46 Aorta ascendente distal 39 x 36 Arco aórtico transverso 31 x 38 Arco aórtico distal 24 x 21 Istmo 17 x 9 Aorta descendente 41 x 39 Aorta infradiafragmática 24 x 23 Aorta a la altura del tronco celíaco 21 x 22 Aorta a la altura de la arteria mesentérica superior 19 x 19 Aorta a la altura de las arterias renales 18 x 18 Aorta infrarrenal 19 x 16 Tronco de la arteria pulmonar de calibre normal. Dilatación de arterias bronquiales hasta 3,3 mm, provenientes de las arterias subclavias. Corazón de tamaño conservado. Calcificación de las arterias coronarias. Linfonodos mediastínicos de tamaño normal. Superficies pleurales y pericardio sin alteraciones. Árbol traqueo-bronquial principal permeable. Pulmones adecuadamente insuflados, sin imágenes de condensación. Nódulo pulmonar de 8 mm en segmento superior del lóbulo inferior izquierdo (imagen 59), que no ha variado significativamente. Esqueleto torácico sin lesiones.

Impresión:
Hallazgos sugerentes de coartación aórtica. Dilatación de la raíz aórtica, de aorta descendente proximal y de arterias bronquiales . Ateromatosis aortocoronaria. Nódulo pulmonar izquierdo estable en tamaño.